HALLAZGOS:
Árbol tráqueo-bronquial principal permeable. Grandes vasos mediastínicos de trayecto y calibre normal. Pulmones bien insuflados, sin imágenes de condensación. Bandas atelectásicas en base izquierda. Nódulos en lóbulos superiores bilaterales y calcificados basales izquierdos, no presentan cambios respecto a examen previo. No se observa derrame pleural. No se observa linfonodos mediastínicos aumentados de tamaño. Corazón de tamaño normal. Nódulo tiroideo izquierdo de 18cm de diámetro mayor.

IMPRESIÓN:
Nódulos pulmonares sin cambios respecto a examen previo.